INFORME DE TC DE TÓRAX

HALLAZGOS:
Vía aérea principal permeable. No se observa imágenes de condensación. Extenso enfisema pulmonar centrolobulillar y paraseptal bilateral. Nódulo pulmonar sólido de 7 mm en segmento basal anterior del lóbulo inferior derecho. Nódulo sólido de 6 mm en segmento basal posterior del lóbulo inferior derecho. Nódulo solido de 4 mm en segmento superior del lóbulo inferior izquierdo. Opacidad focal de 4 mm en la periferia del segmento anterior del lóbulo superior derecho. Pequeños nodulos pulmonares calcificados bilaterales. No se observa derrame pleural ni neumotórax. Grandes vasos mediastínicos de trayecto y calibre conservados. Corazón de tamaño normal. Linfonodos paratraqueales inferiores y subaórticos de hasta 10 mm. Linfonodos hiliares bilaterales de hasta 7 mm a derecha. Aumento de tamaño de la glándula tiroides, con algunas imágenes nodulares hipodensas bilaterales. Esófago distendido, con contenido líquido y gas.

IMPRESIÓN:
Enfisema pulmonar severo. Nódulos pulmonares bilaterales de naturaleza indeterminada. Adenopatías mediastínicas paratraqueales inferiores y subaórticas e hiliares bilaterales. Bocio nodular.